Hallazgos: Árbol traqueo bronquial principal permeable. No se observa focos de condensación ni nódulos pulmonares mayores a 5 mm. Banda atelectásica subsegmentaria basa izquierda. No se observa derrame pleural. Corazón de tamaño normal. Pericardio sin alteraciones. Grandes vasos mediastínicos de calibre y trayecto conservados, sin alteraciones del tejido circundante. Escasas placas calcificadas aórticas. No se observa linfonodos mediastínicos aumentados de tamaño. Esqueleto torácico sin lesiones traumáticas ni infiltrativas evidentes. Pequeña hernia hiatal por deslizamiento.
Impresión diagnóstica: Pequeña hernia hiatal. Ateromatosis aórtica.